Tomografía computada de tórax
Descripción de hallazgos: Examen con adecuada opacificación de la arteria pulmonar y sus ramas, sin identificarse defectos de llene compatibles con trombos. Vía aérea principal permeable, con tubo traqueal a 49 mm de la carina. Disminución del volumen pulmonar bilateral, con menor densidad de las condensaciones bilaterales, especialmente en lóbulos inferiores, las que actualmente corresponden en su mayoría a vidrio esmerilado, y mayor extensión del vidrio esmerilado en LSI, y en língula y LM, lo que puede deberse en parte a posición en prono. Estos hallazgos se asocian a retículo de predominio periférico y bronquiolectasias por tracción de mayor magnitud, que comprometen todos los lóbulos pulmonares. Grandes vasos mediastínicos permeables, de calibre normal. Tronco de la arteria pulmonar mide 29 mm. Sendos catéteres yugulares con extremos distales en vena cava superior. No se observa neumotórax ni derrame pleural. Corazón de tamaño normal, con relación VD/VI menor a 1. No se observa derrame pericárdico. No se observan linfonodos mediastínicos aumentados de tamaño. Sonda gástrica con extremo distal con loop en el cuerpo gástrico. Páncreas de tamaño normal, con algunas calcificaciones en el uncinado sin cambios. Sendos quistes renales bilaterales de aspecto simple de hasta 17 mm a izquierda. No se identifican lesiones óseas de aspecto agresivo.
Impresión: Sin evidencia de tromboembolismo pulmonar. Extensa neumonía multifocal en evolución, con hallazgos imagenológicos que impresionan estar en contexto de etapa fibroproliferativa del síndrome de distrés respiratorio. Resto sin cambios significativos que consignar.